TC de tórax

Descripción de hallazgos:
Buena opacificación de arteria bronquial y sus ramas, no identificando defectos de llene en el árbol arterial pulmonar compatibles con trombos. Tronco de la arteria pulmonar mide 25 mm de diámetro. Cámaras cardiacas de tamaño conservado, con relación VD/VI < 1. Aorta torácica de calibre normal en todos sus segmentos visualizados. Tubo traqueal a 40 mm de la carina. Tráquea, bronquios fuentes, ramas segmentarias derechas y del lóbulo superior izquierdo permeables. Ocupación del bronquio lobar y bronquios segmentarios para el lóbulo inferior izquierdo, con densidad menor a 20 UH y que determina atelectasia parcial. Atelectasia subsegmentaria anterior en el LSD, sin cambios. Persisten los focos de vidrio esmerilado bilateral de predominio peribroncovascular en lóbulos inferiores. No se han agregado imágenes de condensación. Derrame pleural izquierdo laminar, con densidad líquida. Leve cantidad de líquido pericárdico. Mínimo enfisema de partes blandas de la pared torácica. Sonda enteral con extremo distal en fondo gástrico.

Impresión:
Contenido obstructivo de aspecto mucoso en bronquio lobar y ramas segmentarias para lóbulo inferior izquierdo, que determina atelectasia parcial. Persisten los focos de vidrio esmerilado bibasales sin cambios significativos. Leve derrame pleural derecho y pericárdico. Resto del estudio sin cambios.